TC de tórax

Hallazgos:
Tráquea y bronquios principales izquierdos permeables. Extensa opacidad del pulmón derecho, de aspecto neoplasico, evidenciándose solo una pequeña representación del lóbulo superior derecho, en el cual se observa engrosamiento del intersticio peribroncovascular y septal en forma difusa. El bronquio internedio se observa amputado. Extenso derrame pleural derecho, el cual presenta dos lóculos principalmente en sus aspecto anterior y superior, constituyendo un nivel líquido aéreo en estos segmentos. Se observa engrosamiento nodular de las superficies pleurales compatibles con metástasis y densidades laminares secundarias a pleurodesis. A izquierda se identifica un parénquima pulmonar disminuido de volumen con presencia de condensación atelectásica de los segmentos basales del lóbulo inferior, secundario a derrame pleural de carácter moderado a este nivel. Se identifica en este pulmón tres focos de atenuación en vidrio esmerilado de base pleural en el segmento anterior del lobulo superior. El corazón impresiona de tamaño conservado. Moderada cantidad de derrame pericárdico. Adenopatías mediastínicas paratraqueales bilaterales, subcarianes y prevasculares, algunas de hasta 6 cm de diámetro. Aorta con algunas calcificaciones parietales. Calcificaciones en el trayecto de las arterias coronarias. Extenso enfisema subcutáneo que compromete las partes blandas de la región torácica abdominal, cervical e inicio de la extremidad superior derecha.

Impresión:
Masa pulmonar derecha con adenopatias mediastinicas ipsi y contralaterales. Imágenes compatibles con linfangitis en el lobulo superior derecho. Derrame pleural derecho loculado (antecedente de pleurodesis). Derrame pleural izquierdo de moderada cuantia. Focos de atenuación en vidrio esmerilado en el pulmón izquierdo cuya naturaleza no podemos precisar. Derrame pericárdico.